INFORME DE TC DE TÓRAX

HALLAZGOS:
Árbol traqueo-bronquial principal permeable. Pulmones sin imágenes de condensación ni nódulos sospechosos. Atelectasias subsegmentarias bilaterales de predominio basal. Superficies pleurales y pericardio sin alteraciones. Corazón de tamaño normal. Grandes vasos mediastínicos de trayecto y calibre normales. Escasa ateromatosis aórtica. Adenopatías subcarinales e hiliares bilaterales, la mayor de ellas, subcarinal, mide hasta 13 mm en su eje menor. Esqueleto torácico sin lesiones.

IMPRESIÓN:
Adenopatías mediastínicas e hiliares. Atelectasias subsegmentarias bilaterales. Ateromatosis aórtica.